Tomografía computada de tórax
Descripción de hallazgos: Traquea y bronquios permeables, de calibre conservado. No se observan focos de condensación. En la región central hiliar derecha, adyacente al bronquio para el segmento superior y la arteria pulmonar para los segmentos basales se observa un nódulo sólido de 10 mm de diámetro, de contorno espiculado, que mide 10 mm de diámetro, con densidad en rango sólido, luego del uso de contraste endovenoso. Esta lesión se asocia a retracción de la cisura mayor y linfonodos hiliares levemente aumentados de tamaño. En el resto del parénquima se observan algunas opacidades nodulares pequeñas, no mayores de 3 mm. Granuloma calcificado en los lóbulos superiores. Opacidad lineal de aspecto atelectásico - cicatricial en el lobulo inferior izquierdo. Superficies pleurales normales. Grandes vasos mediastínicos de trayecto y calibre normal. Corazón de tamaño normal. Pericardio sin alteraciones. Linfonodos mediastínicos de tamaño normal. No se observan lesiones óseas destructivas.
Impresión: Nódulo pulmonar parahiliar derecho. Linfonodos hiliares derechos levemente aumentados de tamaño. Se sugiere control estricto en un mes y eventual estudio histológico.